TC de tórax
Hallazgos: Estenosis aórtica severa, estudio preoperatorio. Hallazgos. Vía aérea principal permeable, con secreciones en el lumen de la tráquea. No se observa focos de condensación. Leve enfisema pulmonar paraseptal y trazas de enfisema centroacinar. No se identifica nódulos de morfología sospechosa. El tronco arterial pulmonar mide 30 mm. Extensas calcificaciones en los velos de la válvula aórtica. El score de calcio de la válvula aórtica es de 5622 UA. Leve dilatación de la aorta ascendente, mide 41 mm. La aorta presenta placas calcificadas en la porción ascendente, en el arco y, en menor medida, la aorta descendente. Mínimas calcificaciones en el origen de los troncos supraaórticos. Corazón de tamaño conservado. Leve derrame pericárdico. Extensas calcificaciones en arteria coronaria izquierda. No se observaron adenopatías. Marcapasos en región pectoral izquierda, con extremos de electrodos en orejuela derecha y septo apical del VD. Sin lesiones óseas de carácter agresivo. Estrecho contacto entre el pericardio de la tabla interna del esternón. Nódulos exofíticos renales bilaterales hipodensos, de aspecto quístico, el mayor de 73 mm a izquierda. Aneurisma calcificado la periferia de la arteria esplénica.
Impresión: Signos de valvulopatía aórtica. Leve derrame pericárdico. Leve dilatación de aorta ascendente Ateromatosis aortocoronaria. Enfisema pulmonar.